TOMOGRAFÍA COMPUTADA DE TÓRAX

DESCRIPCIÓN DE HALLAZGOS:
Árbol tráqueo-bronquial principal permeable. Foco de condensación subpleural basal izquierdo y focos de vidrio esmerilado subpleural basal derecho. No se observan nódulos sospechosos. Superficies pleurales sin alteraciones. No se observa derrame pleural. Corazón de tamaño normal. Leve derrame pericárdico. Grandes vasos mediastínicos de trayecto y calibre normal. No se observa linfonodos mediastínicos aumentados de tamaño.

IMPRESIÓN DIAGNÓSTICA:
Signos de neumonía multifocal, con hallazgos sugerentes de COVID-19.